TC DE TÓRAX
DESCRIPCIÓN DE HALLAZGOS: Se logra adecuado contraste a nivel de arteria pulmonar y ramas segmentarias. No se observan defectos de llene sugerentes de trombos. Arteria pulmonar a nivel de la bifurcación de calibre normal. Corazón aumantado de tamaño, sin desviación de septo y con relación VD/VI menor a 1. Mínima cantidad de liquido pericardico. Aorta de calibre normal. Placas ateromatosas aorticas calcificadas. Árbol tráqueo-bronquial principal permeable. Opacidades subpleural apical derecha y nodular con calcificaron central en lóbulo superior derecho de aspecto residual. Atelectasia completa del LII y parcial de língula y lóbulo inferior derecho. Moderado derrame pleural izquierdo y laminar derecho. Linfonodos mediastínicos de hasta 12 mm a nivel subcarinal. Hernia hiatal con ascenso de estómago al tórax. Fracturas costales izquierdas antiguas.
IMPRESIÓN: Examen sin evidencias de tromboembolismo pulmonar. Moderado derrame pleural izquierdo y laminar derecho. Atelectasia lobar inferior izquierda y parcial de língula y basal derecha. Cardiomegalia y mínimo derrame pericárdico. Ateromatosis aórtica. Hernia hiatal.